INFORME DE TC DE TÓRAX
HALLAZGOS: Árbol traqueobronquial principal permeable. Pulmones adecuadamente insuflados, sin imágenes de condensación ni nódulos. Superficies pleurales y pericardio sin alteraciones. Corazón de tamaño normal. Grandes vasos mediastínicos de trayecto y calibre normales. La arteria pulmonar mide 21 mm. No se observa linfonodos mediastínicos aumentados de tamaño. Esqueleto torácico sin lesiones. A la altura del 7° cuerpo vertebral, se identifica una lesión esofágica nodular sólida homogénea, que protruye hacia el lumen, dependiente de la pared anterolateral derecha, de 16 x 13 x 18 mm, no oclusiva, que no invade la pared ni otros planos más profundos.
IMPRESIÓN: Nódulo sólido del esófago medio, concordante con diagnóstico de referencia.